TOMOGRAFÍA COMPUTADA DE TÓRAX

DESCRIPCIÓN DE HALLAZGOS:
Tráquea y bronquios principales permeables. Numerosos nódulos pulmonares de evolución variable, algunos estables en tamaño, otros en remisión parcial y otros con progresión de su tamaño. También se observa aparición de lesiones nuevas. A modo de ejemplo el nódulo de 13 mm ubicado en el límite entre el segmento superior del lóbulo inferior derecho y segmento basal posterior ha aumentado de tamaño a 22 mm de diámetro (medía 13) y ha adoptado una forma de condensación lobulillar. En el segmento basal posterior del lóbulo inferior izquierdo ha aparecido un nódulo de 10 mm de diámetro (imagen 209). El nódulo del segmento basal posterior del lóbulo inferior izquierdo que medía 10 mm actualmente mide 6 mm de diámetro (imagen 228). En el segmento lingular inferior apareció un nódulo de 9 mm de diámetro. Adyacente a él se observa disminución de tamaño del nódulo pre existente. Estructuras vasculares mediastínicas sin alteraciones. No se observa linfonodos mediastínicos aumentados de tamaño. Abundantes calcificaciones parietales en la aorta. Calcificaciones en territorio de arterias coronarias. Cámaras cardiacas de tamaño normal. Pericardio fino. No se observa derrame pleural.

IMPRESIÓN DIAGNÓSTICA:
Enfermedad pulmonar multinodular, con lesiones de aparición reciente y aumento de tamaño de otras pre-existentes.